Hallazgos:
Árbol traqueo-bronquial principal permeable. Traqueoceles posteriores derechos. Pulmones adecuadamente insuflados, sin imágenes de condensación. Escasos focos de bronquiolitis aislados. Nódulo sólido de 3 mm en el lóbulo inferior derecho (imagen 206) y otro nódulo subsólido de 3 mm en el lóbulo inferior izquierdo (imagen 140). Superficies pleurales y pericardio sin alteraciones. Corazón de tamaño normal. Grandes vasos mediastínicos de trayecto y calibre normales. No se observan linfonodos mediastínicos aumentados de tamaño. Esqueleto torácico sin lesiones traumáticas ni infiltrativas evidentes.

Impresión:
Escasos focos de bronquiolitis aislados. Pequeños nódulos sólido en el lóbulo inferior derecho y subsólido en el lóbulo inferior izquierdo, de naturaleza indeterminada.